Tomografía computada de tórax
Hallazgos: Tráquea y bronquios principales permeables, de calibre normal. Pulmones adecuadamente insuflados. No se observan nódulos ni focos de condensación. Vasos mediastínicos de calibre conservado. La arteria pulmonar mide 26 mm, la aorta ascendente 24 mm y la descendente 22 mm. Corazón de tamaño normal. Pleura y pericardio sin alteraciones. No se observan linfonodos mediastínicos, hiliares ni parietales aumentados de tamaño. Estructura ósea sin hallazgos significativos.
Impresión: Examen sin hallazgos patológicos.